Informe de TC de tórax

Hallazgos:
Árbol tráqueo-bronquial principal permeable. Grandes vasos mediastínicos de trayecto y calibre normal. Neumotórax izquierdo, de leve cuantía. No se observan imágenes de condensación No se observa derrame pleural. No se observa linfonodos mediastínicos aumentados de tamaño. Corazón de tamaño normal. Con algunas calcificaciones parietales a nivel del arco aórtico y aorta descendente. Aumento de volumen y de densidad de partes blandas axilar izquierdo. Fina imagen radiolúcida en el aspecto anterior del séptimo arco costal izquierdo, sugerente de fractura.

Impresión:
Neumotórax izquierdo de leve cuantía. Cambios posiblemente de origen traumático reciente en región axilar izquierda. Imagen sugerente de fractura costal izquierda.